TOMOGRAFÍA COMPUTADA DE TÓRAX

DESCRIPCIÓN DE HALLAZGOS:
Tráquea y bronquios fuentes permeables. Grandes vasos mediastínicos de calibre y trayecto conservado. Pulmones bien insuflados. No observo condensaciones. Nódulo calcificado de 6 mm en el lóbulo inferior izquierdo. No observo otros nódulos. No observo linfonodos mediastínicos aumentados de tamaño. Corazón de tamaño conservado. Calcificaciones a nivel del arco aórtico y parietal a nivel de la aorta descendente. Aplastamiento del cuerpo de la sexta vertebra dorsal y primera vertebra lumbar.

IMPRESIÓN:
Nódulo pulmonar calcificado de aspecto benigno. Aplastamiento vertebral D6 y L1.